Tomografía computada de tórax
Descripción de hallazgos: Árbol traqueo-bronquial principal permeable. Masa pulmonar del lóbulo inferior izquierdo de compromete principalmente el segmento superior, de base pleural, homogénea, redondeada, que determina incurvación de las estructuras broncovasculares que la rodean, lo que le da el aspecto de una atelectasia redonda. Algunos nódulos pulmonares bilaterales, de distribución aleatoria, que no superan los 5 mm. Tenue vidrio esmerilado peribroncovascular en el lóbulo superior derecho y algunas opacidades lineales subpleurales bilaterales. Engrosamientos pleurales con calcificaciones bilaterales simétricos, que comprometen la superficie pleural mediastínica y diafragmática. Algunos nódulos en la superficie pleural diafragmática bilateral. Derrame pleural laminar a izquierda. Corazón de tamaño normal. Pericardio sin alteraciones. Leve dilatación de la aorta ascendente que mide 40 mm. Placas ateromatosas calcificadas aorto-coronarias y de los vasos supra-aórticos. No se observa linfonodos mediastínicos aumentados de tamaño. Esqueleto torácico sin lesiones. Marcapasos pectoral izquierdo extremo distal de sus electrodos en aurícula y ventrículo derechos.
Impresión diagnóstica: Hallazgos compatibles con enfermedad pleuropulmonar relacionada a asbesto. Derrame pleural laminar izquierdo. Pequeños nódulos pulmonares bilaterales de naturaleza indeterminada. Leve dilatación aneurismática de la aorta ascendente. Ateromatosis cálcica aorto-coronaria y de los vasos supra-aorticos.